TC de tórax

Hallazgos:
Árbol traqueo-bronquial principal permeable. Se identifican múltiples focos en vidrio esmerilado, de distribución al azar, aunque algunos tienden a seguir un patrón peribroncovascular y tener un discreto reticulado. Foco de condensación y atelectasia basal derecho, asociado a leve derrame. Otro foco atelectásico de menor magnitud basal posterior izquierdo. Pericardio sin alteraciones. Corazón de tamaño normal. Grandes vasos mediastínicos de trayecto y calibre normales. No se observan linfonodos mediastínicos aumentados de tamaño. Esqueleto torácico sin lesiones traumáticas ni infiltrativas evidentes. Inc identalmente se identifica contenido denso en la vesícula, probablemente cálculos.

Impresión diagnóstica:
Focos de condensación con atelectasia basal posterior derecha, asociado a leve derrame pleural. Atelactasia basal posterior izquierda Múltiples opacidades e vidrio esmerilado, algunas de ellas peribrocovasculares, De probable origen inflamatorio/infeccioso.